Tomografía computada de tórax
Descripción de hallazgos: Gruesas calcificaciones en el plano valvular aortico. Abundantes placas calcificadas en las paredes del arco aortico y aorta descendente. Aorta ascendente discretamente dilatada (3,9 cm aproximadamente). No se identifican placas calcificadas en sus paredes. Calcificaciones en arteria coronaria descendente anterior. Camaras cardiacas de tamaño normal. Arteria pulmonar de calibre normal. Nódulo con calcificación central de 11 mm. de diámetro en el segmento basal posterior de lóbulo inferior derecho. Nódulo completamente calcificado de 4 mm en el lobulo superior derecho. Dos pequeños nódulos de 3 mm de diámetro en el lobulo inferior derecho. Nodulo de 3 mm de diámetro en el lobulo inferior izquierdo. Bronquiectasias cilíndricas en el lobulo superior derecho.